Hallazgos: Examen con leve artefacto por movimiento cardíaco y buena opacificación de la arteria pulmonar y sus ramas. Dilatación y defectos de llene centrales que comprometen las ramas para el lóbulo superior derecho, con extensión a sus ramas segmentarias y subsegmentarias; la arteria interlobar derecha, sin compromiso de las ramas basales ni del lóbulo medio y la rama arterial para el lóbulo superior , língula y lóbulo inferior a izquierda, también con extensión ramas segmentarias y subsegmentarias. Tronco de la arteria pulmonar de 29 mm de diámetro. Cámaras cardiacas derechas de tamaño aumentado, con relación VD/VI mayor de 1. Restantes vasos mediastínicos sin alteraciones. No se observan linfonodos mediastínicos aumentados de tamaño. Leve derrame pleural izquierdo y laminar a derecha. Árbol traqueo-bronquial principal permeable. Atelectasia de los segmentos basales de los lóbulos inferiores. Tenue vidrio esmerilado periférico en el lóbulo medio y en el segmento superior del lóbulo inferior derecho. Pequeño foco de condensación periférico lingular. Esqueleto torácico sin lesiones traumáticas ni infiltrativas evidentes.
Impresión: Tromboembolismo pulmonar bilateral de aspecto agudo, asociado a signos tomográficos de sobrecarga ventricular derecha. Atelectasias bibasales. Pequeño foco de condensación lingular y vidrio esmerilado periférico en lóbulo medio, que podrían corresponder a infarto - hemorragia pulmonar. Derrame pleural bilateral.